DESCRIPCIÓN DE HALLAZGOS: Árbol traqueo-bronquial principal permeable. Pulmones sin imágenes de condensación ni nódulos. Atelectasias subsegmentarias bilaterales de predominio bibasal mayores a izquierda. Superficies pleurales y pericardio sin alteraciones. Corazón de tamaño normal. Grandes vasos mediastínicos de trayecto y calibre normales. Escasas placas ateromatosas aórticas calcificadas. No se observan linfonodos mediastínicos aumentados de tamaño. Fractura costal antigua del 10º Y 11º arcos posteriores derecho.
IMPRESIÓN DIAGNÓSTICA: Atelectasias subsegmentarias bilaterales de predominio bibasal, mayores a izquierda. Fracturas costales antiguas derechas. Leve ateromatosis cálcica aórtica.